Tomografía computada de tórax
Hallazgos: Tráquea y bronquios principales permeables. Atelectasia parcial del lóbulo inferior derecho. Moderado derrame pleural derecho, con contornos convexos, de similar cuantía y distribución que en examen previo. Actualmente, no se observa derrame pleural izquierdo. Engrosamiento septal y del intersticio axial bilateral sin variaciones. Pequeños nódulos pulmonares bilaterales de hasta 4 mm. Tenues opacidades pulmonar periféricas en vidrio esmerilado bilaterales, inespecíficas, sin cambios significativos. No se observa neumotórax. Grandes vasos mediastínicos de trayecto y calibre conservados, con algunas placas de ateroma parietales aórticas. Corazón levemente aumentado de tamaño. No se observa derrame pericárdico. Linfonodos mediastínicos de tamaño normal. Barras y tornillos de fijación en cuerpos vertebrales T9 y T10. Aumento de volumen de las partes blandas adyacentes a la articulación esternoclavicular izquierda, persistiendo el componente superficial hacia su aspecto anterosuperior, donde han aparecido algunas burbujas de gas y la colección mediastínica adyacente, sin cambios significativos de tamaño. Probable colelitiasis.
Impresión: Proceso inflamatorio de articulación esternoclavicular izquierda, posiblemente en contexto de artritis séptica, sin cambios significativos. Derrame pleural derecho tabicado asociado a atelectasia pasiva del lóbulo inferior, de similar cuantía que en examen previo. Resto del estudio sin variaciones significativas.